Informe de TC de tórax

Hallazgos:
Vía aérea principal permeable. Secreciones traqueales. Leve dilatación bronquial cilíndrica en lóbulos inferiores. Atelectasia parcial de los lóbulos inferiores. No se observa focos de condensación. Nódulo pulmonar sólido de 4 mm en el segmento basal anterior del lóbulo inferior derecho (156). Leve engrosamiento septal liso pulmonar bilateral. Derrame pleural leve bilateral. Glándula tiroides aumentada de tamaño, con nódulos bilaterales y extensión al mediastino superior del lóbulo izquierdo. Grandes vasos mediastínicos permeables y de calibre conservado. Placas de ateroma calcificadas parietales aórticas y en troncos supraaórticos. Corazón aumentado de tamaño por dilatación VI. Calcificaciones coronarias. No se observa derrame pericárdico. No se observaron adenopatías. Linfonodo parcialmente calcificado paratraqueal inferior derecho. Catéter yugular derecho con extremo distal en vena cava superior. Sonda enteral avanzada a estómago.

Impresión:
Signos de edema pulmonar. Leve derrame pleural bilateral. Bronquiectasias bibasales. Dilatación ventricular izquierda. Bocio nodular. Ateromatosis aortocoronaria.